Hallazgos: Árbol traqueo-bronquial principal permeable. Moderada cantidad de secreciones en tráquea. Engrosamiento difuso de las paredes bronquiales. No se observan imágenes de condensación. Opacidades lineales bilaterales subpleurales y tenue en vidrio esmerilado en lóbulo medio y lóbulos inferiores, que pueden estar en contexto de hipoventilación. Leve engrosamiento septal liso de predominio en lóbulos superiores. Atelectasias subsegmentarias bilaterales. No se identifican nódulos pulmonares sospechosos. Algunos nódulos calcificados bilaterales, benignos. Pericardio sin alteraciones. No se observa derrame pleural. Grandes vasos mediastínicos de calibre y trayecto conservados. Placas ateromatosas calcificadas en arco y aorta descendente y de vasos supraaórticos. Corazón de tamaño normal. Calcificaciones en vasos coronarios. No se identifican adenopatías mediastínicas. Severos cambios degenerativos en columna dorsal, con aplastamiento de cuerpos vertebrales dorsales inferiores y lumbares superiores.
Impresión: Engrosamiento septal de predominio en lóbulos superiores, hallazgo que pude traducir cierto grado de congestión. Ateromatosis aortocoronaria y de vasos supraaórticos.